Tomografía computada de tórax

Antecedentes:
Etapificación cáncer de previa.

Hallazgos:
Tráquea y bronquios principales permeables. Nódulo pulmonar poligonal de 5 mm de diámetro en el lóbulo medio (imagen 185), con características de linfonodo intrapulmonar. Estructuras vasculares mediastínicas de trayecto y calibre normales. No se observa linfonodos mediastínicos aumentados de tamaño. Corazón de tamaño normal. Pericardio fino. Superficie pleural lisa.

Impresión:
Sin evidencia de diseminación intratorácica de enfermedad de base.